INFORME DE TC DE TÓRAX

DESCRIPCIÓN DE HALLAZGOS:
Tráquea y bronquios principales permeables. Tubo endotraqueal con extremo a 13 mm de la carina. Extensas áreas de condensación multifocales bilaterales de predominio perihiliar y en zonas dependientes, asociadas a áreas en vidrio esmerilado. Leve engrosamiento septal interlobulillar bilateral. Derrame pleural laminar bilateral. No se observa neumotórax. Grandes vasos mediastínicos de trayecto y calibre normales, con calcificaciones parietales aórticas y en troncos supraaórticos. Corazón de tamaño normal. Calcificaciones en arterias coronarias. No se observa linfonodos mediastínicos aumentados de tamaño. Aumento de densidad del tejido adiposo subcutáneo de la pared toracoabdominal compatible con edema. Tiroides mal definida asociada a moderada cantidad de líquido peritiroideo.

IMPRESIÓN DIAGNÓSTICA:
Focos de condensación bilaterales multifocales. Derrame pleural laminar bilateral. Leve edema intersticial pulmonar. Moderada cantidad de líquido peritiroideo, inespecífico. Ateromatosis cálcica aórtica y de arterias coronarias. Tubo endotraqueal en posición baja.